TOMOGRAFÍA COMPUTADA DE TÓRAX

DESCRIPCIÓN DE HALLAZGOS:
Árbol tráqueo-bronquial principal permeable. Múltiples nódulos pulmonares sólidos, de entre 4 y 21 mm. compatibles con implantes hematogenos, hay una masa espiculada de 32 mm. en segmento medial del LID que determina estenosis bronquial y de la vena pulmonar inferior derecha. Derrame pleural bilateral mayor a derecha. Se observan adenopatías mediastínicas paratraqueales y subcarinales. Grandes vasos mediastínicos de trayecto y calibre normal. Tronco de arteria pulmonar mide 27 mm. Ateromatosis calcica de la aorta. Corazón de tamaño normal. Derrame pericardico laminar. Numerosas lesiones oseas de predominio liticas costales, vertebrales y escapúlares, en el arco lateral de C7 izquierda presenta gran componente de partes blandas. Se observa acuñamiento de vértebra T10 y esclerosis de cuerpo vertebral L1.

IMPRESIÓN:
Enfermedad neoplásica diseminada, con múltiples implantes pulmonares, óseos, nodales mediastinicos y derrame pleural, masa del LID que puede corresponder a lesión primaria o secundaria. Derrame pleural bilateral. Atelectasia cicatrizal del LSD.